Informe de TC de tórax
Hallazgos: Árbol tráqueo bronquial principal permeable. No se observa foco de condensación. En el segmento lateral del lóbulo medio se identifica nódulo sólido calcificado de 3 mm, benigno, de tamaño similar a estudio previo (imagen 207). No se identifican nódulos de carácter sospechoso. Superficies pleurales y pericardio sin alteraciones. Corazón de tamaño normal. Grandes vasos mediastínicos de calibre y trayecto normales. No se observa linfonodos mediastínicos aumentados de tamaño. Esqueleto torácico sin lesiones líticas ni infiltrativas evidentes.
Impresión: Examen sin evidencias de compromiso secundario.